Tomografía computada de tórax
Descripción de hallazgos: Vía aérea principal permeable. Engrosamiento bronquial bilateral. Focos de condensación en el segmento anterior del lóbulo superior derecho, lateral del lóbulo medio y gran parte del lóbulo inferior derecho. Destaca patrón heterogéneo con áreas de menor densidad central de los focos en el lóbulo medio y superior Nódulo sólido de 10 mm en el segmento apical del lóbulo superior derecho. Moderado derrame pleural derecho y leve a izquierda. Fenómenos atelectásicos basales izquierdos. Leve enfisema pulmonar. Leve engrosamiento septal bilateral asociado a tenues opacidades en vidrio esmerilado. Grandes vasos mediastínicos de trayecto conservado. El tronco de la arteria pulmonar mide 31 mm. Linfonodos mediastínicos e hiliares derechos levemente aumentados de tamaño. Corazón globalmente aumentado de tamaño. Leve derrame pericárdico. Calcificaciones en arterias coronarias.
Impresión diagnóstica: Focos de condensación derechos compatibles con neumonía. Dado el patrón visualizado no es posible descartar un tromboembolismo asociado. Moderado derrame pleural derecho y leve a izquierda. Cardiomegalia. Aumento de calibre de la arteria pulmonar. Signos de edema intersticial. Leve derrame pericárdico. Nódulo pulmonar derecho de naturaleza indeterminada. Ateromatosis cálcica de arterias coronarias.